TC de tórax

Descripción de hallazgos:
Árbol traqueo-bronquial principal permeable. Ocupación por secreciones de los bronquios segmentarios y subsegmentarios basal posterior derecho y basales laterales. Pulmones adecuadamente insuflados, sin imágenes de condensación. No se observa nódulos mayores de 5 mm. Atelectasias postero-basales bilaterales y basal antero-medial izquierda. Superficies pleurales y pericardio sin alteraciones. Corazón de tamaño normal. Grandes vasos mediastínicos de trayecto y calibre normales. Ateromatosis aortocoronaria. Stent en la arteria coronaria DA. Adenopatía subaórtica izquierda que mide 10 mm en su eje menor, sin cambios. Espondilosis dorsal. Sin evidencias de lesiones óseas destructivas.

Impresión:
Pequeña adenopatía subaórtica, sin cambios. Ateromatosis aortocoronaria.